TOMOGRAFÍA COMPUTADA DE TÓRAX
HALLAZGOS: Árbol traqueo-bronquial principal permeable. No se identifica focos de condensación. Leve enfisema paraseptal, de predominio en lóbulos superiores. Retículo fino, vidrio esmerilado y bronquiectasias por tracción de distribución tanto subpleural como peribroncovascular, sin gradiente apicobasal significativo, con pequeño foco de panalización en el lóbulo superior derecho, hallazgos con progresión respecto a estudio previo, especialmente en las bases pulmonares. Cuatro nódulos sólidos de 5 mm (imágenes 67, 69, 72 y 78), en el segmento apical del lóbulo superior derecho, sin cambios respecto estudio previo. No se observa el nódulo subsólido presente en el estudio previo. No han aparecido nuevos nódulos. Superficies pleurales y pericardio sin alteraciones. Corazón de tamaño normal, calcificaciones parietales de arterias coronarias. Grandes vasos mediastínicos de trayecto normal. Aumento de calibre del tronco de la arteria pulmonar, mide 33 mm. Adenopatía paratraqueal baja derecha, que mide 14 mm en el eje corto, sin cambios. Cambios degenerativos en columna dorsolumbar. No se observan lesiones infiltrativas óseas evidentes. Ginecomastia bilateral.
IMPRESIÓN: Enfermedad pulmonar difusa fibrosante, inconsistente con UIP, con progresión de la fibrosis respecto a estudio previo. Adenopatía paratraqueal derecha sin cambios. Enfisema pulmonar. Nódulos pulmonares derechos, sin cambios de tamaño respecto a estudio previo. Ateromatosis coronaria.